DESCRIPCIÓN DE HALLAZGOS:
Arbol tráqueo-bronquial principal permeable. Se identifica una pequeña imagen polipoidea de 2 mm en la pared lateral de la tráquea. Atelectasia cicatricial del segmento basal posterior y y lateral del lóbulo inferior izquierdo, de aspecto crónico, asociado a bronquiectasias. No se observan focos de condensación. Enfermedad pulmonar difusa fibrosante caracterizada predominantemente por bronquiolectasias, reticulado de distribución periférica y basal. escasa panalización en la base izquierda. Pequeñas opacidades parcialmente nodulares, de relleno alveolar peribronquiales en la língula y bronquiectasias adyacentes. No se observan nódulos pulmonares mayores de 4 mm. Corazón de tamaño normal. Grandes vasos mediastínicos de calibre y trayecto conservado. Tronco de la arteria pulmonar mide 23 mm. Ateromatosis aórtica y vasos supraaórticos. No se observan linfonodos mediastínicos aumentados de tamaño. Esófago de calibre normal. Esqueleto torácico sin lesiones traumáticas o destructivas. Espondilosis dorsal. En el segmento II hepático se identifica imagen hipodensa de 9 mm de aspecto quístico. Bazo de tamaño normal, se identifican dos imágenes hipodensas de 5 y 6 mm ,se sugiere estudio dirigido.

IMPRESIÓN DIAGNÓSTICA:
Enfermedad pulmonar intersticial con elementos de fibrosis, asociado a colagenopatía. El patrón sugiere una NSIP variedad fibrosa. Pequeñas opacidades de relleno alveolar periférica en la língula, de aspecto inflamatorio-infecciosa Atelectasia cicatricial en el LII